Antecedentes clínicos de síndrome febril en estudio. Imagen en anillo mitral en ecocardiograma. Hallazgos. Aorta de calibre y trayecto normales, con placas de ateroma calcificadas en el cayado y en origen de arteria subclavia izquierda, no obstructiva. No se observan hematomas murales ni flap de disección. Las medidas de la aorta son las siguiente Anillo valvular aórtico 28 x 19 mm. Seno de Valsalva 30 x 32 x 33 mm. Unión sino tubular 24 mm. Aorta ascendente 25 mm. Aorta ascendente distal 23 mm. Cayado aórtico 30 mm. Istmo aórtico 29 mm. Aorta descendente proximal 29 mm. Aorta torácica supradiafragmática 28 mm Corazón aumentado de tamaño, con dilatación ventricular izquierda. Diámetro fin de diástole de 5. 9 cm. La pared septal en cuatro cámaras mide un espesor de 11 mm y la pared lateral mide 7 mm , diámetro fin de sístole ventricular izquierdo es de 3. 4 cm. La impregnación del medio de contraste del miocardio es homogénea, sin focos de hipodensidad. El tracto de salida del ventrículo izquierdo es normal. Motilidad segmentaria ventricular izquierda conservada en sus tres tercios. La aurícula izquierda se encuentra dilatada, alcanzando un área en cuatro cámaras de 37 cm² Valvular mitral sin calcificaciones en anillo. Presenta velos engrosados. Discretos prolapso A2 P2. Planimetría demuestra falta de coaptación central de 0,36 cm2. Válvula aórtica de velos engrosados y esclerosis cálcica incipiente con score de Agatston de 82 UA. No se observan procesos expansivos cardíacos categóricos. FE (%) VFD (mL) VFS (mL) Gasto cardiaco (L/min) Masa (gr) 70 142 (41-81) 42 (20-25) 5,58 77 (63-95) Múltiples placas calcificadas en arterias coronarias en tres vasos. El tronco de la arteria pulmonar mide 33 mm, levemente dilatada. Parénquima pulmonar visible sin con discretas líneas septales probablemente congestivo. Leve dilatación vascular periférica de predominio en ambos lóbulos inferiores que puede corresponder a incipiente sd hepatopulmonar. No se identifican áreas de condensación. Banda atelectásicas bibasales. Múltiples linfonodos intrapulmonares. Aspecto de hepatectomía derecha. Importante circulación colateral con varices periesofágicas. Cirrosis hepática visible. Linfonodo calcificado en mediastino e hilio izquierdo. Catéter epicutáneo derecho con extremo distal en vena cava superior. No se observa derrame pericárdico ni derrame pleural. Ascitis visible.
Impresión: Dilatación ventricular y auricular izquierda. Insuficiencia mitral moderada ya conocida. No se demostró imagen de absceso en región perivalvular mitral. Ateromatosis aortocoronaria. Leve esclerosis valvular aórtica. Leves signos de congestión pulmonar. Signos de hipertensión pulmonar sin cambios.